TOMOGRAFÍA COMPUTADA DE TÓRAX
DESCRIPCIÓN DE HALLAZGOS: Vía aérea principal permeable. No se observa focos de condensación ni nódulos pulmonares de carácter sospechoso. Leve enfisema pulmonar paraseptal y trazas de enfisema centroacinar. No se identificó derrame pleural ni lesiones óseas de carácter agresivo. Grandes vasos mediastínicos de calibre normal. Corazón de tamaño normal, no se observa derrame pericárdico. No se observaron adenopatías. Medio de contraste en el lumen de estómago y asas intestinales visibles, de examen previo.
IMPRESIÓN: Mínimo enfisema pulmonar.